Tomografía computada de tórax
Hallazgos: Árbol traqueo-bronquial principal permeable. Pulmones sin imágenes de condensación. Múltiples nódulos pulmonares sólidos bilaterales de distribución al azar, el mayor de ellos subpleural - pericisural izquierdo de 29 mm (imagen 224). Mínimo enfisema centrolobulillar y paraseptal. No se observa derrame pleural. Superficie pericárdica sin alteraciones. Corazón de tamaño normal. Grandes vasos mediastínicos de trayecto y calibre normales. Placas de ateroma parcialmente calcificadas en el arco aórtico y aorta descendente. Leve dilatación del sistema venoso ácigos. No se observa linfonodos mediastínicos aumentados de tamaño. Linfonodos hiliar derecho de 6 mm y paracardiaco de 5 mm. Disminución de densidad del esqueleto óseo torácico, sin lesiones infiltrativas evidentes. Tiroides de tamaño normal, con algunos nódulos bilaterales hipodensos de hasta 7 mm. Lesión de estirpe lipomatosa en el músculo infraespinoso izquierdo de 48 mm.
Impresión: Múltiples nódulos pulmonares bilaterales compatibles con metástasis. Mínimo enfisema pulmonar. Ateromatosis aórtica. Nódulos tiroideos bilaterales.